Hallazgos: Árbol tráqueo-bronquial principal permeable. Grandes vasos mediastínicos de trayecto y calibre normal. Pequeña placa de ateroma cálcificado en arco aórtico. Pulmones bien insuflados. En el segmento lateral del lóbulo medio se observa pequeñas densidades centrolobulillares con patrón de árbol en brote. Nódulo pulmonar de 5 mm en el segmento superior del lóbulo inferior derecho. No se observa derrame pleural. No se observa linfonodos mediastínicos aumentados de tamaño. Corazón de tamaño normal. Calcificación tiroidea izquierda de 2mm.
Impresión diagnóstica: Los hallazgos descritos en el lóbulo medio es de aspecto inespecífico, pueden corresponder a un foco de bronquiolitis infecciosa. Nódulo pulmonar de naturaleza indeterminada Ateromatosis áortica